TOMOGRAFÍA COMPUTADA DE TÓRAX
Antecedentes clínicos de shock séptico de foco no precisado. Daño hepático crónico. Terapia de reemplazo renal. Coagulopatía. Se dispone de tomografía computada previa del 27 de agosto de 2018 para comparar. Hallazgos. Tubo endotraqueal en posición baja. Algunas secreciones traqueobronquiales. Persisten signos de congestión pulmonar bilateral sin variación. Progresión del derrame pleural bilateral, moderado. Atelectasia completa del lóbulo inferior izquierdo y parcial del lóbulo inferior derecho y lóbulo superior izquierdo. Corazón y grandes vasos sin variación. Persiste catéter venoso yugular izquierdo con extremo distal en aurícula derecha. Persisten adenopatías en grupos pectoral izquierdo y axilares, sin cambios. No se han agregado adenopatías mediastínicas ni axilares. No se han agregado lesiones óseas destructivas. Sonda enteral avanzada a abdomen. Signos de edema arte blandas de la pared toracoabdominal, especialmente a izquierda.
IMPRESIÓN: Progresión del derrame pleural bilateral. Atelectasia de lóbulos inferiores y lóbulo superior izquierdo. Persisten signos de congestión pulmonar bilateral. Resto del examen sin variación significativa respecto del control previo del 27 de agosto del 2018.